Informe de TC de tórax

Hallazgos:
Adecuado contraste de arteria pulmonar y ramas principales. No se observa defectos de llene sugerentes de trombos. Tronco de la arteria pulmonar de calibre normal. Cámaras cardiacas de tamaño conservado, con una relación VD-VI menor a 1. Aorta torácica permeable y de calibre conservado. Linfonodos mediastínicos de tamaño normal. Vía aérea principal permeable. No se observan focos de condensación. No se observa derrame pleural.

Impresión:
Examen sin evidencia de tromboembolismo pulmonar.